Tomografía computada de tórax
Hallazgos: Tráquea y bronquios principales permeables. Valoración de parénquima pulmonar limitada por artefactos de movimientos respiratorios. Enfisema pulmonar moderado a severo de distribución preferente de centro lobulillar y predominio en lóbulos superiores. Alteración de la vía aérea caracterizado por leve engrosamiento parietal, y bronquio-estenosis en los segmentarios basales del lóbulo inferior izquierdo, donde se ve escaso parénquima pulmonar distal, lo que indica un patrón obliterativo. Finas bandas atelectásicas en el lóbulo medio y la língula. No se demuestra nódulos pulmonares sospechosos. Corazón de tamaño normal. Aorta torácica con calcificación parietal extensa. El tronco de la arteria pulmonar mide 27 mm. No se demostró adenopatías mediastínicas axilares ni supraclaviculares. En los cortes abdominales se ve varias lesiones renales que impresionan corresponder a quistes.
Impresión: Moderado enfisema pulmonar. Alteración de la vía aérea, con un área de patrón obliterativo en el lóbulo inferior izquierdo. Ateromatosis cálcica de la aorta. Quistes renales.